Tomografía computada de tórax

Hallazgos:
Examen limitado por artefacto de movimiento. Aorta torácica de calibre y trayecto conservados en todos sus segmentos. No se observa extravasación del medio de contraste, hematomas ni aneurismas. Múltiples placas parietales calcificadas. A nivel infrarrenal se observan tres placas ulceradas. Estenosis a nivel de la aorta abdominal distal, previo a la bifurcación, de aproximadamente 50% del calibre del vaso. Estenosis a nivel de la iliaca común izquierda de aproximadamente 50% del calibre del vaso. Como variante anatómica arteria subclavia derecha aberrante con origen en el arco aórtico a la izquierda de la traquea y cruce a derecha retroesofágico. Origen de ambas carótidas internas en un tronco común. Ateromatosis de arterias coronarias. Tronco celiaco permeable, sin áreas de estenosis. Arteria mesentérica superior permeable, con un área de estenosis de aproximadamente el 50% a 12 mm de su origen. Arteria renal derecha con estenosis crítica a nivel de su origen y paso filiforme del medio de contraste. Arteria renal izquierda con estenosis de aproximadamente 70% a nivel de su origen. No se observan formaciones aneurismáticas. Tronco de la arteria pulmonar de 24 mm de diámetro. Corazón de tamaño aumentado, principalmente aurícula izquierda. Algunas burbujas de gas en aurícula derecha. Linfonodos mediastínicos de tamaño aumentado hasta 12 mm en ubicación paratraqueal inferior derecha. Árbol traqueo-bronquial principal permeable. Leve derrame pleural bilateral con atelectasia de segmentos adyacentes. Marcapaso con electrodo en ventrículo derecho. Hígado de forma, tamaño y densidad normales, sin lesiones focales. Vía biliar extrahepática levemente aumentada de calibre hasta 9 mm, Vesícula biliar escleroatrófica. Páncreas, bazo, y glándulas suprarrenales de forma y tamaño normales. Riñón derecho atrófico. Riñón izquierdo de forma y tamaño normal, con áreas de disminución del grosor del parénquima. No se observa nefrolitiasis ni hidronefrosis. Vejiga colapsada. Útero de tamaño normal. No se observan masas anexiales. Estómago poco distendido. Hernia hiatal por deslizamiento. Intestino delgado y colon de disposición y calibre normales. Ganglios mesentéricos calcificados. No se observa líquido libre peritoneal ni linfonodos retroperitoneales mayores a 10 mm.

Impresión:
Placas con úlceras penetrantes a nivel de la aorta abdominal infrarrenal. Severa enfermedad ateromatosa aorto iliaca con compromiso de arterias viscerales, destacando estenosis crítica de arteria renal derecha. Ateromatosis de arterias coronarias Cardiomegalaia. Algunas burbujas de gas en aurícula derecha. Linfonodos mediastínicos de tamaño aumentado Leve derrame pleural bilateral Vía biliar extrahepática levemente aumentada de calibre sin factor obstructivo evidente. Atrofia renal derecha y signos de nefropatía a izquierda